TOMOGRAFÍA COMPUTADA DE TÓRAX
DESCRIPCIÓN DE HALLAZGOS: Tráquea y bronquios principales permeables. Tenues opacidades en vidrio esmerilado en lóbulo superior derecho, asociado a engrosamiento de los bronquios regionales. La aorta y la arteria pulmonar son de calibre normal, hay numerosos linfonodos de hasta 8 mm en la región paratraqueal inferior. Hay derrame laminar pericárdico y pleural bilateral de leve cuantía. No observo lesiones óseas.
IMPRESIÓN: Leve derrame pleural y pericárdico. Tenue opacidad en vidrio esmerilado del lóbulo superior derecho, puede corresponder a contenido hemático de acuerdo con antecedentes o ser de origen inflamatorio infeccioso. Adenopatias mediastinicas.